Informe de TC de tórax
Hallazgos: Árbol tráqueo-bronquial principal permeable. No se observa focos de condensación ni nódulos pulmonares mayores a 4 mm. Superficies pleurales y pericardio sin alteraciones. Corazón de tamaño normal. Aorta aumentada de calibre, mide hasta 43 mm en su segmento ascendente, con calcificaciones parietales. Tronco de la arteria pulmonar de calibre conservado. No se observa linfonodos hiliares ni mediastínicos mayores a 10 mm. Esqueleto torácico sin lesiones destructivas. Pequeñas hernias diafragmáticas posteriores bilaterales con contenido adiposo.
Impresión: Sin hallazgos sugerentes de enfermedad neoplásica en el tórax. Dilatación de aorta ascendente y ateromatosis aortica.